Descripción de hallazgos:
Vía aérea central permeable. Escasas secreciones adosadas a la pared de la tráquea y bronquio izquierdo. Impactación mucosa en bronquios basales del lóbulo inferior izquierdo. Pulmones poco insuflados, alteración difusa caracterizada por opacidad reticular de distribución preferente basal periférica sin panal, que respecto a estudio previo no ha variado significativamente. Escasa opacidades centrolobulillares en lóbulo superior derecho. Nódulo ovalado con lobulaciones en lóbulo inferior izquierdo de 23 mm (imagen 236) sin cambios significativos. Superficies pleurales, pericardio sin alteración. Corazón de tamaño normal. Calcificación severa de las arterias coronarias, y moderada de la aorta torácica. Leve aumentado de tamaño de linfonodos mediastínicos multicompartimental. Acuñamiento anterior de vértebras dorsales medias, con aspecto de fracturas flexos compresivos no recientes.

Impresión:
Nódulo pulmonar del lóbulo inferior izquierdo, que permanece estable. Alteración pulmonar difusa fibrosa, patrón de posible UIP, morfológicamente estable. Focos de bronquiolitis en lóbulo superior derecho. Ateromatosis cálcica aortocoronaria.